INFORME DE TC DE TÓRAX

HALLAZGOS:
Opacidades espontáneamente hiperdensas irregulares periféricas en banda, en ambos lóbulos superiores, que distorciona la arquitectura pulmonar, asociadas a bronquiectasias por tracción. Septos engrosados y zonas en vidrio esmerilado, asociadas a opacidades reticulares escasas, sin panalizacion en las bases. Minimo enfisema centroacinar. Árbol tráqueo-bronquial principal permeable. Grandes vasos mediastínicos de trayecto y calibre normal. Pulmones bien insuflados, sin imágenes de condensación. Pequeño nódulo pulmonar de 4 mm en segmento lateral del LM. Derrame pleural derecho leve. No se observa linfonodos mediastínicos aumentados de tamaño. Corazón aumentado de tamaño, mayor en cavidades izquierdas. Derrame laminar del pericardio. Aorta elongada, con calcificaciones parietales. Arterias coronarias con calcificaciones. Hígado aumentado de densidad hasta 70 UH.

IMPRESIÓN DIAGNÓSTICA:
Focos hiperdensos de condensación retractiles, asociado a finas opacidades reticulares, compatible con daño pulmonar por amiodarona, sin elementos de fibrosis. Pequeño nódulo pulmonar de aspecto indeterminado. Leve derrame pleural derecho. Cardiomegalia. Ateromatosis aórtica y coronaria.